INFORME DE TC DE TÓRAX
HALLAZGOS: Árbol traqueo-bronquial principal permeable. Pulmones sin imágenes de condensación. En este control han aparecido nuevos nódulos pulmonares sólidos bilaterales y otros visibles previamente han crecido de tamaño. El mayor de ellos mide 7 mm de diámetro, subpleural, ubicado en el segmento apical del LII (imagen 180), no visible en examen previo. Leve derrame pleural derecho. Corazón de tamaño normal. Pericardio sin alteraciones. Grandes vasos mediastínicos de trayecto y calibre normales. No se observa linfonodos mediastínicos aumentados de tamaño. Esqueleto torácico sin lesiones traumáticas ni infiltrativas evidentes.
IMPRESIÓN DIAGNÓSTICA: Nódulos pulmonares bilaterales de mayor número y tamaño que en examen previo, pueden corresponder a metástasis de primario conocido. Leve derrame pleural derecho.